TC de tórax
Descripción de hallazgos: Tráquea y bronquios principales permeables. Tráquea con morfología en "vaina de sable". No se observa focos de condensación ni nódulos pulmonares de morfología sospechosa. Moderado derrame pleural derecho y leve a izquierda, sin signos organización, con densidad de agua. Grandes vasos mediastínicos permeables y de calibre normal. Catéter de diálisis yugular derecho con extremo distal en la unión cavo atrial. Corazón de tamaño normal. No se observa derrame pericárdico. Glándula tiroides heterogénea. No se observaron adenopatías. Esqueleto torácico sin lesiones infiltrativas o traumáticas.
Impresión: Derrame pleural bilateral mayor a derecha.